TOMOGRAFÍA COMPUTADA DE TÓRAX

HALLAZGOS:
Arbol traqueobronquial principal permeable. Engrosamiento difuso de las paredes bronquiales. Focos peribronquiales de incremento por atenuación del parénquima pulmonar en vidrio esmerilado bilaterales. No observo masas pulmonares ni áreas de condensación. Nódulos pulmonares densamente calcificados en el segmento basal lateral del lóbulo inferior derecho, y linfonodos hiliares ipsilaterales densamente calcificados. No hay adenopatías mediastínicas, aorta de calibre normal con calcificación del arco, arteria pulmonar de calibre normal. Corazón de tamaño normal, pericardio fino y sin derrame. No observo lesiones óseas. No hay derrame pleural ni pericárdico.

IMPRESIÓN DIAGNÓSTICA:
Focos de aumento de la atenuación en vidrio esmerilado, posiblemente de naturaleza inflamatoria- infecciosa. Nódulos calcificados asociados a adenopatías hiliares ipsilaterales calcificadas también, compatibles con proceso granulomatoso antiguo en lóbulo inferior derecho. Ateromatosis cálcica aórtica.